TOMOGRAFÍA COMPUTADA DE TÓRAX
DESCRIPCIÓN DE HALLAZGOS: Tráquea y bronquios principales permeables. No se observan imágenes de condensación ni nódulos pulmonares sospechosos. Grandes vasos mediastínicos de trayecto y calibre normal. Escasas placas ateromatosas hipodensas en aorta descendente. No se observa derrame pleural. Pericardio sin alteraciones. Corazón de tamaño normal. No se observa linfonodos mediastínicos aumentados de tamaño. Nódulos axilares izquierdos calcificados. Esqueleto torácico sin lesiones infiltrativas ni traumáticas evidentes. Cambios degenerativos de la columna dorsal.
IMPRESIÓN: Leve ateromatosis aórtica..